DESCRIPCIÓN DE HALLAZGOS: Árbol traqueo-bronquial principal permeable. Pulmones adecuadamente insuflados, sin imágenes de condensación ni nódulos sospechosos. Atelectasias en banda en el segmento lingular inferior. Superficies pleurales y pericardio sin alteraciones. Corazón de tamaño normal. Evidente asimetría grosor de la pared ventricular, mayor en el septo. Grandes vasos mediastínicos de trayecto y calibre normales. Como variante anatómica, se observa arco aórtico bovino. No se observa linfonodos mediastínicos aumentados de tamaño. Esqueleto torácico sin lesiones.
IMPRESIÓN: Asimetría del grosor de la pared ventricular izquierda, con mayor grosor en el septo, como hallazgo incidental. Se sugiere evaluación dirigida si clínicamente se justifica.